Informe de TC de tórax

Descripción de hallazgos:
Árbol traqueo-bronquial principal permeable. Pulmones sin imágenes de condensación. Nódulo pulmonar sub-sólido de 7 mm en el lóbulo inferior izquierdo (imagen 118), sin cambio de tamaño significativo. Nódulo subpleural sólido de 7 mm en el segmento basal lateral del lóbulo inferior derecho, parcialmente calcificado sin cambios. Otras opacidades nodulares de morfología triangular adosados a la cisura, los de mayor tamaño a izquierda de hasta 6 mm, con el aspecto de linfonodos intrapulmonares y que tampoco muestran cambios con respecto al estudio previo. Algunos nódulos calcificados. Corazón de tamaño normal. Grandes vasos mediastinicos de tamaño y calibre normal. Mínima ateromatosis aortica calcificada. Pleura y pericardio sin alteraciones. No se observan linfonodos mediastinicos mayores a 10 mm. Cambios postquirúrgicos de mastectomía derecha con resección ganglionar axilar ipsilateral. Se observan algunos pequeños linfonodos en la región axilar, no mayores de 10 mm y sin cambios significativos. Imagen nodular en el espesor del tejido celular subcutáneo de la pared torácica derecha (imagen 212), ya presente en estudio previo, con mínimo aumento de tamaño, actualmente mide 8 mm (antes 7 mm). Esqueleto torácico sin lesiones de aspecto infiltrativo ni destructivo evidentes. Hemangiomas en cuerpos vertebrales de T7 y T11 y cambios degenerativos en columna dorsal. Pequeña lesión focal hipodensa hepática de 11 mm, con densidad líquida en este estudio no contrastado, que pudiera corresponder a un quiste.

Impresión:
Cambios postquirúrgicos de mastectomía derecha y resección ganglionar axilar ipsilateral. Nódulo pulmonar sub-sólido en el lóbulo inferior izquierdo, sin cambios significativos de tamaño. Mínima ateromatosis aórtica.